Tomografía computada de tórax
Hallazgos: Árbol traqueo-bronquial principal permeable. Secreciones en el lumen de la tráquea. Opacidades lineales en el segmento lateral del lóbulo medio y segmento basal anterior del lóbulo inferior derecho, con leve retracción pleural, en relación a secuelas de fracturas, de aspecto cicatricial. No se observa imágenes de condensación ni nódulos sospechosos. Superficies pleurales y pericardio sin alteraciones. Corazón de tamaño conservado. Leve dilatación de la aorta ascendente, mide 41 mm. El resto de los grandes vasos mediastínicos mantiene trayecto y calibre normales. Ateromatosis calcificada aortocoronaria, con mínimo compromiso de la raíz aórtica y la aorta descendente. No se observa calcificaciones en la aorta ascendente tubular. No se observa linfonodos mediastínicos aumentados de tamaño. Secuelas de fracturas de la 5ta, 6ta y 7ma costillas derechas. Estrecho contacto del tercio distal del cuerpo del esternón con el pericardio.
Impresión: Leve dilatación de la aorta ascendente. Ateromatosis aortocoronaria. Secuelas de fracturas costales derechas.